TC de tórax

Hallazgos:
Vía aérea principal permeable. No se observa focos de condensación. Han aparecido incontables nódulos pulmonares bilaterales de distribución aleatoria que comprometen todos los segmentos pulmonares, los sólidos de mayor tamaño miden 9 mm en el segmento lingular superior (imagen 194), 9 mm en anteromedial del LII (imagen 247), 7 mm en basal lateral del LII (imagen 244) y 6 mm en el superior del LID (imagen 195). Hay múltiples de ellos más pequeños agrupados que tienen atenuación en vidrio esmerilado. Se asocia a áreas de tenue engrosamiento septal y del intersticio peribronquial, de aspecto nodular. Bandas atelectásicas lingular inferior y basal izquierda. No se observa derrame pleural. Adenopatías hiliares derechas de hasta 10 mm, no visibles en estudio previo. Corazón de tamaño normal. Calcificaciones coronarias. Leve derrame pericárdico. Grandes vasos mediastínicos de calibre normal. Placas de ateroma mixtas aórticas y de troncos supraaórticos, con placa ulcerada en el arco aórtico estable. No se observa lesiones óseas de aspecto agresivo. Cambios degenerativos multisegmentarios de la columna vertebral, con algunas fracturas por aplastamiento con leve depresión de las plataformas superiores de los cuerpos dorsales bajos, sin cambios.

Impresión:
Aparición de múltiples nódulos pulmonares bilaterales compatibles con implantes secundarios. Adenopatías hiliares derechas y algunos signos de linfangitis carcinomatosa. Leve derrame pericárdico. Ateromatosis aortocoronaria y de troncos supraaórticos, con placa ulcerada en el arco estable.